Hallazgos:
Tráquea y bronquios principales permeables. No se identifican imágenes de condensación ni nódulos pulmonares sospechosos. Superficies pleurales y pericardio sin alteraciones. Grandes vasos mediastínicos de calibre y trayecto normales. Corazón de tamaño normal. No se identifican adenopatías mediastínicas ni axilares. Remanente de tejido tímico en mediastino anterior. Esqueleto torácico sin lesiones de aspecto destructivo ni infiltrativo evidentes.

Impresión:
Cáncer testicular en seguimiento, sin evidencia de diseminación torácica.